Informe de TC de tórax

Hallazgos:
Tráquea, vía aérea central permeable. No observo masas pulmonares, finas opacidades reticulares inespecíficas focales en la región cortical del lóbulo inferior derecho. Signos de una cirugía de revascularización miocárdica. Aorta torácica de calibre normal presentando ateromatosis del arco y origen de la subclavia izquierda. Arteria pulmonar de calibre normal. No hay derrame pleural ni pericárdico. Corazón de tamaño normal.

Impresión:
No se demuestra lesión neoplásica torácica.